Informe de TC de tórax
Hallazgos: Árbol traqueo-bronquial principal permeable. Leve engrosamiento bronquial. No observo focos de condensación ni nódulos pulmonares sospechosos. Pequeña opacidad nodular de morfología poligonal adosada en ápice pulmonar izquierdo de 3 mm (imagen 37), con el aspecto de linfonodo intrapulmonar. Atelectasias subsegmentarias en lóbulo superior izquierdo, língula y segmentos basales del lóbulo inferior derecho. Mínimo enfisema paraseptal y centrolobulillar aislado de predominio en lóbulos superiores. Superficie pleural y pericardio sin alteraciones. Corazón de tamaño normal. Grandes vasos mediastínicos de trayecto y calibre normal. Tronco de la arteria pulmonar mide 25 mm. No observo linfonodos mediastínicos mayores a 10 mm .Pequeño linfonodo paracardiaco de 4mm y retrocrurales de hasta 5 mm. Esqueleto torácico sin lesiones infiltrativas ni destructivas evidentes. Disminución difusa de la densidad ósea.
Impresión: Estudio sin evidencia de diseminación torácica de primario conocido. Mínimo enfisema pulmonar.